INFORME DE TC DE TÓRAX
HALLAZGOS: Árbol traqueobronquial principal permeable. Imagen nodular en el tercio superior de la tráquea. Múltiples nódulos pulmonares de distribución difusa, algunos marginados por tenue vidrio esmerilado. Superficies pleurales y pericardio sin alteraciones. Corazón de tamaño normal. Grandes vasos mediastínicos de trayecto y calibre normales. Masa con densidad partes blandas prevertebral en mediastino superior impresiona corresponder a con un conglomerado adenopático.
IMPRESIÓN DIAGNÓSTICA: Conglomerado adenopático mediastínico y múltiples nódulos pulmonares que impresionan corresponder a implantes secundarios.